HALLAZGOS: Traquea y bronquios principales permeables y de calibre normal. Leve disminución de volumen del lóbulo inferior derecho. Moderado derrame pleural izquierdo, asociado a condensación del lóbulo inferior con broncograma aéreo en su interior. No se observan nódulos pulmonares. Grandes vasos de configuración y calibre normal. Ateromatosis aórtica. Corazón de tamaño conservado. No se observan linfonodos hiliares o mediastínicos aumentados de tamaño. Cambios post quirúrgicos en la región gastroesofágica.
IMPRESIÓN: Moderado derrame pleural izquierdo con condensación del lóbulo inferior.